Informe de TC de tórax
Descripción de hallazgos: Arbol tráqueo bronquial principal permeable. A nivel del lóbulo pulmonar superior derecho se observa pequeño nódulo en vidrio esmerilado de 5 mm. de diámetro mayor. A nivel del lóbulo pulmonar inferior izquierdo se observa nódulo sólido redondeado de 7 mm. de diámetro mayor. Quiste pulmonar de 1 cm. de diámetro a nivel del lóbulo pulmonar inferior izquierdo de aspecto enfisematoso. Grandes vasos mediastínicos de trayecto y calibre conservados. No se observan linfonodos aumentados de tamaño. Superficies pleurales y pericárdicas sin alteraciones. Corazón de tamaño normal. Esqueleto torácico sin alteraciones. Lesiones focales hepáticas hipodensas compatibles con quistes.
Impresión: Nódulo en vidrio esmerilado en lóbulo superior derecho de 5 mm y nódulo sólido en lóbulo inferior izquierdo de 7 mm. de naturaleza indeterminada.